Informe de TC de tórax

Hallazgos:
Leve artefacto movimiento respiratorio, lo que degrada la imagen. Árbol traqueo-bronquial principal permeable. No se observa imágenes de condensación ni nódulos sospechosos. Superficie pleural y pericardio sin alteraciones. Corazón de tamaño normal, con leve compresión y desviación a izquierda. Grades vasos mediastínicos de trayecto y calibre normales. No se observa linfonodos mediastínicos ni axilares aumentados de tamaño. Depresión cóncava del esternón, con caracteres de pectus excavatum. El índice de Haller es: 2.95. Pequeña depresión en relación de aspecto posterior de algunos discos vertebrales. No se observan lesiones óseas traumáticas ni infiltrativas.

Impresión diagnóstica:
Pectus excavatum. Resto de examen sin alteraciones.